INFORME DE TC DE TÓRAX

DESCRIPCIÓN DE HALLAZGOS:
Pulmones hipoinsuflados. Vía aérea principal permeable. Focos de condensación en el lóbulo medio y opacidades en vidrio esmerilado periféricas en el lóbulo superior izquierdo. Atelectasia parcial de los lóbulos superiores e inferiores. Moderado neumotórax derecho, asociado a neumomediastino y enfisema de las partes blandas cérvico-torácicas de predominio derecho. No se observa desviación mediastínica significativa. No se observa derrame pleural. Corazón de tamaño normal. Pericardio fino. Grandes vasos mediastínicos permeables, de calibre normal. Ateromatosis aórtica. Adenopatías hiliares bilaterales de hasta 11 mm. Fracturas desde la primera hasta la octava costillas derechas en su aspecto anterior-lateral , no desplazadas. Fracturas del aspecto anterior desde la primera hasta la quinta costillas izquierdas y del aspecto posterior de la sexta y séptica costillas ipsilaterales, no desplazadas. Fractura levemente conminuta del tercio medio de la clavícula izquierda, de aspecto reciente. Nódulo tiroideo derecho de 4 mm.

IMPRESIÓN:
Moderado neumotórax derecho, asociado a neumomediastino y enfisema de las partes blandas cérvico-torácicas. Ocupación del espacio aéreo de los lóbulos superior izquierdo y medio, pueden corresponder a focos de contusión pulmonar. Fracturas recientes desde primera hasta la octava costillas derechas y desde la primera hasta la séptima costillas izquierdas, no desplazadas. Fractura levemente conminuta del tercio medio de la clavícula izquierda, reciente. Atelectasia parcial de los lóbulos superiores e inferiores. Adenopatías hiliares bilaterales. Ateromatosis aórtica leve.